Informe de TC de tórax

Hallazgos:
Tráquea semicolapsada en espiración. Bronquios principales permeables. Significativa disminución del engrosamiento septal y de la extensión de los focos parcheados de vidrio esmerilado bilaterales. Persisten tenues focos de vidrio esmerilado en lóbulos superiores. Pequeños nódulos centrolobulillares en lóbulo medio de leve menor tamaño. Ha aparecido un nódulo subsólido de 5 mm en el segmento lingular superior (imagen 174). No se identifica derrame pleural ni pericárdico. Corazón de tamaño normal. Grandes vasos mediastínicos de calibre conservado. Tronco arteria pulmonar mide 29 mm. Ateromatosis aórtica, coronaria y de vasos supraaórticos. Catéter epicutáneo derecho con extremo distal en vena cava superior. No se observan linfonodos mediastínicos, hiliares ni axilares aumentados de tamaño. Fractura por aplastamiento del cuerpo vertebral de L1, sin cambios.

Impresión:
Disminución de los signos de congestión pulmonar y de los focos de vidrio esmerilado visibles en estudio previo. Resto sin cambios significativos que consignar.